TC de tórax

Descripción de hallazgos:
Árbol traqueo bronquial principal permeable. No se observa imágenes de condensación. Atelectasias subsegmentarias en lóbulos inferiores. Fino retículo periférico pulmonar bibasal. Nódulo sólido pulmonar de 10 mm en el lóbulo superior izquierdo (imagen 51, serie 4). Superficies pleurales y pericardio sin alteraciones. Corazón de tamaño normal. Dilatación de la aorta en su porción ascendente, mide 43 x 44 mm. Placas calcificadas parietales aórticas en todos sus segmentos, incluyendo la raíz y la aorta ascendente distal. Severa calcificación de arterias coronarias. Placas cálcicas en vasos supraaórticos. Tronco de la arteria pulmonar mide 26 mm. No se observa linfonodos mediastínicos aumentado de tamaño. Esqueleto torácico sin lesiones traumáticas ni destructivas. Calcificación puntiforme en el seno renal derecho.

Impresión diagnóstica:
Ateromatosis aortocoronaria y de vasos supraaórticos. Dilatación de la aorta ascendente. Nódulo pulmonar izquierdo de naturaleza indeterminada. Fino retículo pulmonar bibasal, inespecífico, puede traducir enfermedad intersticial inicial. Microlitiasis renal derecha.